Informe de TC de tórax
Hallazgos: Árbol traqueo-bronquial principal permeable. Pulmones poco insuflados. No se observan focos de condensación. Opacidades reticulares bilaterales periféricas, asociadas a bronquiolectasias por tracción, de mayor extensión respecto a estudio previo. No se observa panalización. No se observa nódulos mayores a 6 mm. Cambios cicatriciales en ambas regiones apicales de los pulmones. No se observa derrame pleural ni pericárdico. Tronco de la arteria pulmonar aumentado de calibre, mide 32 mm. Calcificaciones parietales aórticas y de troncos supraaórticos. Corazón de tamaño normal, con calcificaciones coronarias. Adenopatías mediastínicas de hasta 13 mm en su eje corto. Esqueleto torácico sin lesiones infiltrativas.
Impresión: Enfermedad pulmonar difusa con elementos de fibrosis, de mayor extensión que estudio previo. Ateromatosis cálcica aortocoronaria y de troncos supraaórticos. Dilatación del tronco de la arteria pulmonar. Adenopatías mediastínicas.